Informe de TC de tórax

Hallazgos:
Aorta de configuración y calibre conservado. Ateromatosis. No se observan imágenes de trombos ni hallazgos sugerentes de una disección aórtica. Arteria pulmonar de calibre normal. La aorta ascendente mide 3.3 y la descendente 2.5 cm medidas a nivel del tronco de la arteria pulmonar. No se observan linfonodos mediastínicos aumentados de tamaño. Ateromatosis de arterias coronarias. Enfisema pulmonar centrolobulillar y paraseptal asociado a la presencia de bulas de hasta 2.2 cm. En el parénquima no se observan focos de condensación ni nódulos. Opacidades basales posteriores de aspecto atelectásico.

Impresión diagnóstica:
Examen sin hallazgos sugerentes de disección aórtica. Ateromatosis aórtica y de arterias coronarias. Enfisema pulmonar.